TC DE TÓRAX
HALLAZGOS: Examen técnicamente adecuado con suficiente contraste a nivel de la arteria pulmonar y sus principales ramas. No se observan defectos de llene sugerente de trombo en el tronco de la arteria pulmonar ni en sus principales ramas. El tronco de la arteria pulmonar mide hasta 20 mm. Relación VD/VI menor a 1. Aorta y troncos supraaórticos de calibre y trayecto conservado. Placas ateromatosas marginales en la aorta descendente torácica. Corazón de tamaño normal. Superficie pericárdica sin alteraciones. No se observan linfonodos mediastínicos mayo de 10 mm de diámetro menor. No se observa derrame pleural. Árbol traqueo-bronquial principal permeable. Pequeñas atelectasias lineales bibasales No se observa foco de condensación ni neumotórax. Porciones visibles del esqueleto óseo lesiones traumáticas destructivas evidentes. Vesícula parcialmente visible, con imagen de densidad cálcica en su interior. Granuloma calcificado del segmento IVa.
IMPRESIÓN DIAGNÓSTICA: Examen sin evidencia de nódulo pulmonar. Pequeñas atelectasias lineales bibasales. Ateromatosis aórtica marginal.. Colecistolitiasis